Tomografía computada de tórax

Hallazgos:
Árbol tráqueo-bronquial principal permeable. Grandes vasos mediastínicos de trayecto y calibre normal. Algunas placas ateromatosas calcificadas aorticas. Calcificaciones en el plano de la válvula aortica. Corazón de tamaño normal. Pulmones bien insuflados, con algunas opacidades focales en vidrio esmerilado en el lóbulo superior derecho y en menor grado en lóbulos inferior y medio de este pulmón. Imagen aislada de enfisema centrolobulillar en el segmento superior del lóbulo inferior derecho. Nodulo subpleural de 4 mm de diámetro en el segmento apical del lobulo superior derecho. No se observa derrame pleural ni pericárdico. No se identifican linfonodos mediastínicos aumentados de tamaño. Acuñamiento anterior de cuerpos vertebrales T8 y T11.

Impresión diagnóstica:
Nódulo pulmonar de aspecto indeterminado. Las opacidades en vidrio esmerilado descritas posiblemente traducen un cuadro infeccioso. Se sugiere controlar. Fractura por aplastamiento de cuerpos vertebrales T8 y T11.